Informe de TC de tórax
Descripción de hallazgos: Adquisición con artefacto de movimiento respiratorio y en espiración, lo que limita la interpretación de imagen. Vía aérea principal permeable con secreciones traqueales. No se observa focos de condensación. Nódulo sólido bien delimitado de 6 mm en el segmento medial del lóbulo medio. Atelectasias subsegmentarias en las bases pulmonares. Superficies pleurales y pericardio sin alteraciones. Tronco de la arteria pulmonar mide 30 mm. Aorta de calibre conservado, con placa de ateromatosis. Corazón de tamaño normal. No se observa linfonodos mediastínicos aumentados de tamaño. No se observa lesiones óseas destructivas en el esqueleto torácico. Tumor sólido exofítico dependiente del plano cutáneo en el hombro izquierdo.
Impresión: Nódulo pulmonar sólidodel lóbulo medio, de naturaleza indeterminada. Ateromatosis aórtica.